Hallazgos:
Árbol traqueo-bronquial permeable. Leve engrosamiento de las paredes bronquiales. No se observa focos de condensación. Opacidades en vidrio esmerilado y retículo intralobulillar de predominio subpleural, de lóbulos inferiores, con bronquiolectasias por tracción asociadas, mayor a derecha. No se observa panalización. Moderado enfisema paraseptal y centrolobulillar e imágenes quísticas pulmonares, de predominio de lóbulos superiores. No se observa nódulos sospechosos. Superficies pleurales y pericardio sin alteraciones. Corazón de tamaño normal. Aorta y tronco de la arteria pulmonar de trayecto y calibre normales. Placas de ateroma calcificado de la aorta, tronco braquiocefálico derecho y carótida común izquierda Linfonodo de 11 mm paratraqueal inferior derecho. Esqueleto torácico sin lesiones traumáticas ni infiltrativas evidentes. Nódulo hipodenso cortical renal derecho de 36 mm, posiblemente quiste.

Impresión:
Enfisema, quistes pulmonares y signos de neumonía intersticial descamativa, con algunos elementos de fibrosis, hallazgos que son compatibles con enfermedad pulmonar asociada a tabaco. Pequeña adenopatía paratraqueal inferior derecha. Ateromatosis aórtica y arterias supraaórticas.